Tomografía computada de tórax

Descripción de hallazgos:
Árbol traqueo-bronquial principal permeable. Significativa progresión en la extensión y densidad del compromiso parenquimatoso pulmonar, actualmente con áreas asociadas a engrosamiento septal liso y desarrollo de focos de condensación peribroncovasculares y periféricos en LM, língula y lóbulos inferiores. Se ha resuelto el derrame pleural derecho. Ha disminuido de volumen la AD. Derrame pericárdico moderado, de discreta menor cuantía en recesos más caudales y posteriores. Grandes vasos mediastínicos de trayecto y calibre normales. Se ha instalado un catéter venoso de inserción periférica derecho con extremo distal en AD. Adenopatías mediastínicas de hasta 16 mm, sin cambios. No se observan lesiones de aspecto destructivo en el esqueleto torácico.

Impresión diagnóstica:
Significativa progresión del compromiso parenquimatoso pulmonar, con mayor extensión del vidrio esmerilado y desarrollo de condensaciones. Persiste moderado derrame pericárdico, de discreta menor cuantía. Se ha resuelto el derrame pleural derecho. Resto sin cambios significativos.